TC de tórax

Descripción de hallazgos:
Árbol tráqueo-bronquial principal permeable. Grandes vasos mediastínicos de trayecto y calibre normal. Pulmones bien insuflados, sin imágenes de condensación. Enfisema paraseptal de predominio en lóbulos superiores. Se observa nódulo de 5 mm en LSD. Se visualizan dos pequeñas bulas, una paracardíaca derecha y la otra en LSI que miden 13 mm. No se observa derrame pleural. No se observa linfonodos mediastínicos de tamaño sobre 10 mm, hay linfonodos visibles en situación preaortica y paratraqueal inferior derecha, levemente hiperdensos. Corazón de tamaño normal. Aumento de grosor del pericardio hasta 5 mm. , con áreas de mayor densidad compatible con calcificaciones. No visualizo derrame pericardico. Ginecomastia bilateral.

Impresión:
Aumento de grosor de pericardio con áreas de calcificación, compatible con diagnóstico de referencia. Pequeño nódulo pulmonar derecho, de aspecto indeterminado. Dos pequeñas bulas aisladas. Enfisema pulmonar.